TOMOGRAFÍA COMPUTADA DE TÓRAX
DESCRIPCIÓN DE HALLAZGOS: Gran masa de adenopatías confluentes en mediastino medio y posterior, que se extiende hacia los hilios y la región cervical. El diámetro mayor de esta masa en el eje transverso es de aproximadamente 10 cm, en la region subcarinal. La tráquea se observa desviada por la masa descrita pero sin compromiso de su lumen. Aorta y arteria pulmonar de calibre conservado y permeables. Cavidades cardíacas sin alteraciones. Parénquima pulmonar con densidad tomográfica conservada, sin focos de condensación ni nodulos. No se observa derrame pleural.
IMPRESIÓN: Masa de adenopatías confluentes en mediastino, compatibles con un proceso linfoproliferativo.